TC DE TÓRAX

DESCRIPCIÓN DE HALLAZGOS:
Aorta torácica de calibre y trayecto conservados en todos sus segmentos. No se observan flaps de disección, hematomas intramurales ni úlceras penetrantes. Tronco de la arteria pulmonar de calibre normal, mide 27 mm de diámetro. Corazón de tamaño normal. Linfonodos mediastínicos de tamaño normal. Superficies pleurales y pericardio sin alteraciones. No se observa derrame. Árbol traqueo-bronquial principal permeable. No hay imágenes de condensación ni nódulos sospechosos. Fenómenos hipoventilatorios y atelectasias subsegmentarias bibasales. Pequeños focos de enostosis en el séptimo arco costal izquierdo y en la apófisis espinosa de T4. Espondilosis dorsal. Nódulo tiroideo derecho. Hernia hiatal por deslizamiento.

IMPRESIÓN:
Examen sin evidencias de síndrome aórtico agudo.